TC de tórax

Hallazgos:
Tráquea y bronquios principales de calibre normal, permeables. No se identifican lesiones nodulares pulmonares focos de condensación. Discreto engrosamiento pleuroparenquimatoso apical bilateral, posiblemente residual. Superficies pleurales sin engrosamientos o derrame. Corazón de tamaño de tamaño normal. Arteria pulmonar de calibre normal. Aorta de calibre y trayecto normales. Vena cava superior y tronco vasculares supraaórticos de calibres conservados. No se identifican adenopatías mediastínicas ni axilares. Porciones visibles de la glándula tiroides y del esófago sin lesiones. No se identifican lesiones óseas de carácter destructivo o infiltrativas.

Impresión:
Control Ca testicular tratado. Examen sin evidencia de compromiso metastásico por su enfermedad de base.